TOMOGRAFÍA COMPUTADA DE TÓRAX
HALLAZGOS: Examen técnicamente adecuado, con buena opacificación de la arteria pulmonar y sus ramas. No se observan defectos de llene en el árbol arterial pulmonar compatibles con trombos. Tronco de la arteria pulmonar mide 33 mm de diámetro. Cámaras cardiacas de tamaño conservado, con relación VD/VI < 1. Ateromatosis cálcica de la arteria coronaria izquierda. La aorta ascendente mide 33 mm y su porción descendente 24 mm. Árbol traqueo-bronquial principal permeable. Pulmones adecuadamente insuflados, sin imágenes de condensación ni nódulos. Pequeño quiste de 7 mm en el segmento lingular superior. Finas bandas atelectásicas basales derechas. Superficies pleurales y pericardio sin alteraciones. Corazón de tamaño normal. Linfodos mediastínicos paratraqueales superiores e inferiores derechos y subaórticos, los mayores de hasta 14 mm en el nivel paratraqueal inferior derecho. Esqueleto torácico sin lesiones traumáticas ni infiltrativas evidentes. Páncreas de forma y tamaño normal. A nivel de su cola se observa un nódulo de 15 mm que realza en fase arterial y persiste sutilmente en fase portal.
IMPRESIÓN DIAGNÓSTICA: Examen sin evidencias de tromboembolismo pulmonar. Dilatación del tronco de la arteria pulmonar. Adenopatías mediastínicas. Tumor hipervascular de la cola pancreática que puede corresponder a un tumor de origen neuroendocrino. Ateromatosis cálcica de coronaria izquierda.